Tomografía computada de tórax
Descripción de hallazgos: Examen técnicamente adecuado, con buena opacificación de la arteria pulmonar y sus ramas. No se observan defectos de llene en el árbol arterial pulmonar compatibles con trombos. Tronco de la arteria pulmonar de 26 mm de diámetro. Cámaras cardiacas de tamaño conservado, con relación VD/VI < 1. Grandes vasos mediastínicos sin alteraciones. Calcificaciones parietales de la aorta. No se observan linfonodos mediastínicos mayores de 10 mm. Aumento del número de linfonodos subcarinales. Pulmones adecuadamente insuflados, sin imágenes de condensación ni nódulos mayores de 3 mm. Enfisema pulmonar centrolobulillar y paraseptal con bulas de predominio en lobulo superior derecho de hasta 60 mm. Superficies pleurales y pericardio sin alteraciones. Árbol traqueo-bronquial principal permeable. Leve engrosamiento bronquial. Esqueleto torácico sin lesiones traumáticas ni infiltrativas evidentes. Nódulo tiroídeo izquierdo de 9 mm. Engrosamiento difuso nodular irregular del esófago torácico. En imágenes de abdomen superior se observa hígado de bordes nodulares.
Impresión: Examen sin evidencias de tromboembolismo pulmonar. Enfisema pulmonar. Bulas de predominio en LSD. Ateromatosis aórtica. Signos de daño hepatico cronico. Engrosamiento parietal esofágico. Se sugiere endoscopía. ¿Várices esofágicas? Nódulo tiroideo izquierdo. Se sugiere caracterizar con ecografía.